Hallazgos: Tráquea y bronquios principales permeables. Nódulo sólido poligonal de 3 mm en el segmento basal posterior del lóbulo inferior derecho, sin cambios respecto a estudio previo (imagen 183). Superficies pleurales y pericardio sin alteraciones. Grandes vasos mediastínicos de calibre y trayecto conservados. Corazón de tamaño normal. No se observan linfonodos mediastínicos ni axilares aumentado de tamaño. Tiroides aumentada de tamaño, con nódulos bilaterales sin variación significativa. Pequeña hernia hiatal por deslizamiento. Reservorio de quimioterapia en región pectoral derecha con extremo distal en vena cava superior.
Impresión: Pequeño nódulo pulmonar con características de linfonodo intrapulmonar, estable en tamaño